Descripción de hallazgos:
Árbol traqueobronquial principal permeable. Han aumentado significativamente los focos de vidrio esmerilado parcheados en el LSI y en los segmentos basales del LII, agregándose focos de vidrio esmerilado y de condensación en el segmento apical y posterior del LSD y en el segmento superior del LID. También se han agregado focos de relleno alveolar en el segmento apicoposterior del LSI. Engrosamiento septal interlobulillar liso bilateral leve, en el pulmón izquierdo constituye un patrón de "empedrado". Se ha instalado un catéter multipropósito en el espacio pleural basal lateral derecho. Disminución del derrame pleural derecho, actualmente moderado, con densidad líquida y signos de loculación, con algunas burbujas de gas en su interior y realce pleural. Reexpansión parcial del pulmón derecho. Persiste derrame pleural izquierdo laminar. Grandes vasos mediastínicos de trayecto y calibre habitual. Corazón de tamaño normal. No se ha agregado derrame pericárdico. Adenopatías paratraqueales derechas y subaórticas de hasta 11 mm, de mayor tamaño. Esqueleto óseo sin lesiones de aspecto agresivo. Reservorio de quimioterapia en hemitórax derecho con extremo distal en vena cava superior. Catéter venoso yugular izquierdo con extremo distal en vena cava superior.

Impresión:
Significativo aumento de los focos de vidrio esmerilado y aparición de focos de condensación bilaterales. Adenopatías mediastínicas. Derrame pleural derecho moderado, con caracteres sugerentes de exudado, de menor cuantía. Resto sin cambios.